Descripción de hallazgos:
Tubo traqueal muy cercano a la carina. Bronquios principales permeables. En el parénquima pulmonar se observan focos de relleno alveolar bilateral que predominan en las regiones medias e inferiores de ambos pulmones, tanto de ubicación central como periférica. Derrame pleural bilateral relativamente simétrico. No se visualizan nódulos pulmonares. Leve engrosamiento septal. En el mediastino los grandes vasos presentan configuración y calibre conservado. Corazón de tamaño normal. Leve a moderado derrame pericárdico. No se observa linfonodos hiliares aumentados de tamaño. En el mediastino prevascular se observan linfonodos de hasta 1.2 cm de diámetro. En la región clavicular y pectoral derecha se observa hiperdensidad de los planos musculares lo que puede estar dado por extravasación de medio de contraste.

Impresión:
Derrame pleural bilateral. Condensación pulmonar bilateral, de características no específicas y que podría corresponder a un compromiso infeccioso. Derrame pericárdico.